Hallazgos:
Examen técnicamente adecuado, con buena opacificación de la arteria pulmonar y sus ramas. No se observan defectos de llene en el árbol arterial pulmonar compatibles con trombos. Grandes vasos mediastínicos de trayecto normal. Algunas placas cálcicas en arco aórtico. Tronco de la arteria pulmonar de calibre aumentado, mide 34 mm de diámetro. Corazón de tamaño aumentado. Cámaras cardiacas con relación VD/VI < 1. Leve derrame pericárdico, con realce lineal de las hojas pericardicas. Adenopatia prevascular anterior a aortaascendente, de 9 mm. Árbol traqueo-bronquial principal permeable. Extensos focos de condensación en LM, segmentos basales del LID, segmento lingular del LSI y de todo el LII. No se observan nódulos sospechosos. Moderado derrame pleural bilateral mayor a derecha Múltiples lesiones líticas en cuerpos vertebrales dorsales y cuarto arco costal posterior derecho. Fracturas por aplastamiento de los cuerpos vertebrales T6 , T8 hasta T11

Impresión:
Examen sin evidencias de tromboembolismo pulmonar. Extensos focos de condensación. Moderado derrame pleural bilateral. Leve derrame pericardico, signos de pericarditis. Signos de hipertensión pulmonar. Compromiso óseo difuso atribuible a enfermedad de base (mieloma) según lo descrito.